INFORME DE TC DE TÓRAX
HALLAZGOS: Examen limitado por artefacto de movimiento. Árbol traqueo-bronquial principal permeable. Pulmones poco insuflados, engrosamiento septal interlobulillar subpleural bilateral asociado a pequeñas áreas de vidrio esmerilado, las cuales son más extensas a nivel de ambos segmentos basales posteriores. No se observan focos de condensación. Nódulo paracisural en cisura menor de 6 mm, compatible con linfonodo intrapulmonar. Leve derrame pericárdico. Derrame pleural bilateral de leve cuantía, mayor a derecha Corazón aumentado de tamaño. Grandes vasos mediastínicos de trayecto y calibre normales. No se observan linfonodos mediastínicos aumentados de tamaño. Nódulo tiroideo hipodenso derecho. Esqueleto torácico con leves cambios degenerativos en su segmento inferior.
IMPRESIÓN DIAGNÓSTICA: Engrosamientos de los septos interlobulillares que puedeb corresponder a Signos de congestión pulmonar o una linfangitis carcinomatosa. Derrame pleural bilateral leve mayor derecha. Cardiomegalia. Leve derrame pericárdico. Nódulo tiroideo derecho hipodenso, se sugiere estudio dirigido.